TC de tórax

Hallazgos:
Árbol tráqueo-bronquial principal permeable. Pulmones bien insuflados, sin imágenes de condensación. Nódulo sólido de 5 mm en el segmento lateral del lóbulo medio. No se observa derrame pleural. No se observa linfonodos mediastínicos aumentados de tamaño. Corazón de tamaño normal. Calcificaciones en arterias coronarias. Grandes vasos mediastínicos de trayecto y calibre normal. Edema del tejido celular subcutáneo. Disminución de la densidad del esqueleto axial.

Impresión:
Nódulo pulmonar sólido del lóbulo medio, de naturaleza indeterminada. Ateromatosis coronaria.